TC DE TÓRAX

HALLAZGOS:
Tráquea y bronquios permeables, de calibre conservado. Parénquima pulmonar de estructura normal, sin focos de condensación ni nódulos mayores de 3 mm. Finas bandas de aspecto atelectásico basal bilateral. Superficies pleurales normales, sin derrame. Arteria pulmonar de calibre límite superior (30 mm). Aorta torácica de calibre conservado. Corazón de tamaño normal. Calcificaciones en arterias coronarias. Linfonodos hiliares y mediastínicos de tamaño normal. Osteopenia. Leve disminución de altura de cuerpos vertebrales dorsales en la región media.

IMPRESIÓN DIAGNÓSTICA:
Finas bandas atelectásicas subsegmentarias basales. Ateroesclerosis aórtica y coronaria.